INFORME DE TC DE TÓRAX

DESCRIPCIÓN DE HALLAZGOS:
Árbol traqueo-bronquial principal permeable. Sin imágenes de condensación ni nódulos pulmonares sospechosos. Foco de vidrio esmerilado en el segmento medial del lóbulo medio. Superficies pleurales y pericardio sin alteraciones. Corazón de tamaño normal. Grandes vasos mediastínicos de trayecto y calibre normales, con algunas placas ateromatosas parcialmente calcificadas en el arco aórtico. Masa de partes blandas con calcificaciones gruesas y varios pequeños nódulos hipodensos en su interior, ubicada la región cervical inferior central, con extensión al mediastino superior, bien delimitada, mide 54 mm en el eje mayor en el plano axial, que impresiona de origen tiroideo. Signos de hemitiroidectomía derecha. Esqueleto torácico sin lesiones. Calcificaciones gruesas mamarias bilaterales.

IMPRESIÓN:
Masa de partes blandas cervical inferior y mediastínica superior, con aspecto de bocio nodular endotorácico. Foco de vidrio esmerilado del lóbulo medio, inespecífico. Ateromatosis aórtica.